TC de tórax

Hallazgos:
Árbol tráqueo bronquial principal permeable. Grandes vasos mediastínicos de trayecto y calibre normal. Pulmones adecuadamente insuflados, sin imágenes de condensación ni nódulos mayores a 3 mm. No se observan linfonodos mediastínicos aumentados de tamaño. No se observa derrame pleural ni neumotórax. Corazón de tamaño normal. No se observa derrame pericárdico.

Impresión diagnóstica:
Examen sin hallazgos de significado patológico.